Tomografía computada de tórax

Hallazgos:
Se logra adecuada opacificación de la arteria pulmonar y sus ramas. No se identifican defectos de llene compatibles con trombos. El defecto progresivo de opacificación de la rama lobar inferior derecha parece corresponder a artefacto de flujo. Grandes vasos mediastínicos de trayecto y calibre normal. El tronco de la arteria pulmonar mide 28 mm. Corazón de tamaño normal. Pericardio sin alteraciones. Árbol tráqueo-bronquial principal permeable. Tubo endotraqueal se ubica a 5,7 cm de la carina. Neumomediastino. No se identifican colecciones mediastínicas. Extenso compromiso pulmonar difuso caracterizado por extensas áreas de relleno alveolar, bronquiolectasias por tracción y áreas de panalización que predominan en ambos lóbulos inferiores, asociado a áreas de vidrio esmerilado que predominan en lóbulos superiores. No se observa derrame pleural ni neumotórax. No se observa linfonodos mediastínicos aumentados de tamaño. Hematoma axilar y retropectoral derecho, sin signos de sangramiento activo. Sonda enteral con extremo distal en abdomen. Cateter Swanz-Ganz bien situado, con extremo distal en rama derecha de la arteria pulmonar.

Impresión diagnóstica:
Examen sin signos de tromboembolismo pulmonar actual. El defecto descrito en el LID impresiona corresponder a artefacto por enlentecimiento de flujo. Enfermedad pulmonar intersticial difusa con patrón no UIP. Focos de condensación multilobar. Neumomediastino. Hematoma partes blandas región axilar-pectoral derecha.